DESCRIPCIÓN DE HALLAZGOS:
Vía aérea principal permeable. Opacidades en vidrio esmerilado bilaterales, la mayoría de morfología redondeada, que comprometen todos los lóbulos pulmonares, con distribución predominantemente peribroncovascular. Se asocian a focos de relleno alveolar y nódulos centrolobulillares en el lóbulo inferior izquierdo, algunos con morfología en “árbol en brote”. No se observa derrame pleural ni neumotórax. Grandes vasos mediastínicos de calibre normal. Corazón de tamaño normal. No se observa derrame pericárdico. Adenopatía aortopulmonar de 13 mm de diámetro en el eje menor. No se aprecian lesiones óseas traumáticas ni de carácter agresivo.

IMPRESIÓN DIAGNÓSTICA:
Neumonía multifocal, con patrón sugerente de COVID-19. Se asocia a signos de bronquiolitis infecciosa en el lóbulo inferior izquierdo. Adenopatía mediastínica.